Tomografía computada de tórax
Descripción de hallazgos: El segmento intratorácico de las venas yugulares interna, subclavias, troncos venosos y de vena cava superior se ven permeables, sin estenosis ni signos de trombosis. El segmento visible de la vena cava inferior es de calibre normal permeable. No observo evidencias de drenaje venoso anómalo. Aorta torácica de calibre y trayecto adecuado en todos sus segmentos. Examen técnicamente adecuado, con buena opacificación de la arteria pulmonar y de sus ramas. No se observan defectos de llene en el árbol arterial pulmonar compatible con trombos. Tronco de la arteria pulmonar de 19 mm. de diámetro. Cámaras cardíacas de tamaño conservado, con relación VD/VI menor que 1. Grandes vasos mediastínicos sin alteraciones. No se observan linfonodos mediastínicos aumentados de tamaño. Superficies pleurales y pericardio sin alteraciones. Árbol tráqueo bronquial principal permeable. Pulmones poco insuflados, sin imágenes de condensación. Densidades reticulares periféricas subpleurales en ambos lóbulos inferiores, que impresionan como fenómenos hipoventilatorios. Se identifica un nódulo sólido poligonal adosado subpleural, de 5 mm. en el segmento ápicoposterior del lóbulo superior izquierdo (imagen 31) y otro nódulo sólido poligonal pericisural , de 5 mm. en el segmento superior del lóbulo inferior izquierdo (imagen 92) compatible con linfonodos intrapulmonares. Esqueleto torácico sin lesiones.
Impresión: El estudio angiográfico en fase venosa del tórax sin hallazgos de significado patológico.